INFORME DE TC DE TÓRAX

HALLAZGOS:
Árbol tráqueo-bronquial principal permeable. Grandes vasos mediastínicos de trayecto y calibre normal. Reservorio de quimioterapia subcutáneo en hemitórax izquierdo con extremo distal de catéter en vena innominada. Pulmones bien insuflados, sin imágenes de condensación ni nódulos. No se observa derrame pleural. No se observa linfonodos mediastínicos aumentados de tamaño. Corazón de tamaño normal.

IMPRESIÓN:
Sin evidencias macroscópicas de diseminación intratoracica de su enfermedad de base.